TC de tórax
Hallazgos: Lobectomía superior derecha. Elementos metálicos de sutura en hilio derecho. Dos nódulos en vidrio esmerilado de 2 y 3 mm cada uno en el segmento superior del LID (img 44), presentes en estudios previos, sin variaciones en tamaño. Bandas atelectásicas bibasales. Vasos mediastínicos de calibre conservado. Calcificaciones parietales aórticas y de arterias coronarias. No se observan linfonodos mediastínico, hiliares ni parietales aumentados de tamaño. Corazón de tamaño normal. No se observa derrame pleural ni pericárdico. Signos de espondilosis dorsal.
Impresión: Lobectomía superior derecha. Pequeños nódulos subsolidos en LID de naturaleza indeterminada, sin cambios respecto a estudios previos.